Hallazgos: Se logra adecuado contraste a nivel de arteria pulmonar y ramas segmentarias. No se observa defectos de llene sugerentes de trombos. Arteria pulmonar a nivel de la bifurcación de calibre normal. Cámaras cardiacas de tamaño normal, sin desviación de septo y con relación VD/VI menor a 1. Restantes vasos mediastínicos de trayecto y calibre normal. Placas de ateroma parcialmente calcificadas aórticas y en arteria subclavia izquierda. Árbol tráqueo-bronquial principal permeable. No se observa focos de condensación. Discretas opacidades reticulares de distribución declive, probablemente hipoventilatorias. No se observa derrame pleural. No hay linfonodos mediastínicos aumentados de tamaño. Esqueleto torácico sin lesiones destructivas. Dilatación de la via biliar de hasta 10 mm en el colédoco.
Impresión diagnóstica: Examen sin evidencias de tromboembolismo pulmonar. Ateromatosis aórtica. Leve dilatación de la vía biliar extrahepática.